Tomografía computada de tórax

Hallazgos:
Vía aérea principal permeable. No se observa focos de condensación. Enfisema paraseptal y centrolobulillar bilateral. Persisten los pequeños nódulos pulmonares bilaterales menores a 3 mm sin variaciones de tamaño respecto a examen previo. También persisten la opacidad focal en vidrio esmerilado en la periferia del segmento basal lateral del lóbulo inferior derecho sin cambios. No se observa derrame pleural. Aorta torácica permeable, con leve dilatación de la porción ascendente y placas de ateroma parcialmente calcificada parietales. Tronco de la arteria pulmonar de calibre normal. Corazón de tamaño normal. Calcificaciones en arterias coronarias. Linfonodos mediastínicos de tamaño normal. Cambios postquirúrgicos en esófagico distal. Reservorio de quimioterapia en pared tóracica anterior izquierda con catéter con extremo en vena cava superior. Pequeñas imágenes osteoblásticas en la cabeza humeral izquierda compatible con focos de enostosis.

Impresión:
Pequeños nódulos pulmonares bilaterales de naturaleza indeterminada y opacidad focal en vidrio esmerilado del lóbulo inferior derecho sin variaciones significativas de tamaño. Enfisema pulmonar. Ateromatosis cálcica aórtica, de tronco supraaórticos y arterias coronarias y dilatación leve de aorta ascendente.